Informe de TC de tórax
Hallazgos: Aorta torácica de calibre y trayecto conservados en todos sus segmentos. Tronco de la arteria pulmonar de 20 mm de diámetro. Se logra opacificar adecuadamemente ramas principales y segmentarias, y no se observan defectos de llene en el árbol arterial pulmonar compatibles con trombos. Tampoco se identifican trombos en la vena cava superior. Cámaras cardiacas de tamaño conservado, con relación VD/VI < 1. Catéter yugular derecho con extremo distal en aurícula derecha. Venas subclavias y yugular izquierda permeables. Grandes vasos mediastínicos sin alteraciones. No se observan linfonodos mediastínicos aumentados de tamaño. Superficies pleurales y pericardio sin alteraciones. Árbol traqueo-bronquial principal permeable. Imágenes reticulares intralobulillares en las bases posterior de ambos LI sugerentes de hipoventilación. Atelectasia basal lateral izquierda. No observo imágenes de condensación. Numerosos nódulos pulmonares bilaterales, algunos de ellos en vidrio esmerilado. Los de mayor tamaño se encuentran en el segmento anterior del LSI (I:73) de 4 mm y língula de 5 mm (I:129). No observo adenopatías. Fracturas costales antiguas de T3, T4, T11 y T12 a derecha y de T3 a izquierda.
Impresión: Examen sin evidencia de trombosis de los principales vasos mediastínicos. Nódulos pulmonares bilaterales de naturaleza indeterminada.